Informe de TC de tórax
Hallazgos: Tráquea y bronquios permeables, de calibre conservado. Parénquima pulmonar sin focos de condensación. Pequeño nódulo calcificado en el lóbulo superior derecho, sin cambios. Superficies pleurales normales. Grandes vasos mediastínicos y corazón sin variaciones. No se observan adenopatías hiliares o mediastínicas. No se identifican lesiones óseas.
Impresión: Examen sin hallazgos sugerentes de diseminación de su enfermedad en el tórax.